TOMOGRAFÍA COMPUTADA DE TÓRAX
DESCRIPCIÓN DE HALLAZGOS: Vía aérea central permeable. Múltiples opacidades parcheadas en vidrio esmerilado periféricas y peribroncovasculares que comprometen todos los segmentos pulmonares, algunas de ellas asociadas a tenue engrosamiento septal. No se observa focos de condensación ni nódulos sospechosos evidentes. Quiste aéreo de 15 mm en língula. Superficies pleurales sin alteraciones. Corazón de tamaño normal. Calcificaciones coronarias y en el plano valvular aórtico. Pericardio fino. Aorta asendente aumentada de calibre mide aproximadamente 48 mm, disminuyendo progresivamente a distal. Tronco de la arteria pulmonar mide 33 mm. Placas cálcicas en arco. Elongación de troncos supraaórticos. Adenopatías paraaórtica paratraqueal inferior derecha y subcarinal de hasta 13 mm. Pequeña hernia hiatal por deslizamiento. Tiroides de tamaño normal, con nódulo izquierdo de 13 mm. Disminución de la densidad hepática. No se observa lesiones óseas de aspecto agresivo. Cambios degenerativos multisegmentarios de columna dorsal.
IMPRESIÓN DIAGNÓSTICA: Hallazgos pulmonares altamente sugerentes de neumonía por COVID-19. Adenopatías mediastínicas, de aspecto reactivo. Dilatación de la aorta ascendente y del tronco de la arteria pulmonar. Ateromatosis aortocoronaria. Hernia hiatal. Nódulo tiroideo izquierdo. Esteatosis hepática difusa.